Informe de TC de tórax

Descripción de hallazgos:
Tráquea y bronquios principales permeables y de calibre conservado. Granulomas calcificados en ambos pulmones sin significado patológico. No se observan focos de condensación. Superficies pleurales normales. Grandes vasos de configuración y calibre conservado. Corazón de tamaño normal. No se observa linfonodos hiliares o mediastínicos aumentados de tamaño. Hernia hiatal por deslizamiento. No se observan lesiones óseas. Nódulos tiroídeos como hallazgo incidental.

Impresión:
Examen negativo para diseminación secundaria intratorácica. Hernia hiatal y nódulos tiroideos como hallazgo incidental.